TC DE TÓRAX
HALLAZGOS: Tráquea y bronquios fuentes permeables. Leve engrosamiento de las paredes bronquiales bilateral. En el segmento apicoposterior del lóbulo superior izquierdo se identifica una imagen redondeada con contenido aéreo, de paredes delgadas, bien definidas, que mide aproximadamente 24 x 28 x 70 mm, que impresiona en continuidad con la vía aérea, asociada a bandas parenquimatosas densas, bronquiectasias por tracción y signos de disminución de volumen del pulmón adyacente. Fenómenos atelectásicos en los lóbulos inferiores. No se observa derrame pleural ni neumotórax. Pequeños focos de engrosamiento pleural apical bilateral de aspecto residual. Grandes vasos mediastínicos de calibre conservado. Defecto de llene en rama arteria pulmonar para el segmento superior del lóbulo inferior derecho, con disminución de calibre y número de estructuras vasculares hacia distal. Corazón de tamaño normal. Linfonodos mediastínicos de tamaño normal. Nódulo sólido suprarrenal izquierdo de 21 mm. Pequeño nódulo sólido en el tejido adiposo subcutáneo superficial del epigastrio, a nivel de la línea media, de 5 mm, inespecífico.
IMPRESIÓN DIAGNÓSTICA: Cambios de aspecto cicatricial en el lóbulo superior izquierdo. Tromboembolismo pulmonar de aspecto crónico en el lóbulo inferior derecho. Nódulo suprarrenal izquierdo de naturaleza indeterminada.